TC de tórax

Hallazgos:
Examen técnicamente adecuado, con buena opacificación de la arteria pulmonar y sus ramas. No se observan defectos de llene en el árbol arterial pulmonar compatibles con trombos. Tronco de la arteria pulmonar de 22 mm de diámetro. Cámaras cardiacas de tamaño conservado, con relación VD/VI < 1. Grandes vasos mediastínicos sin alteraciones. Se identifican linfonodos mediastínicos aumentados tamaño. No se identifica derrame pleural. Pericardio sin alteraciones. Árbol traqueo-bronquial principal permeable. Escasas secreciones en la tráquea. Pulmones con opacidades parcheadas en vidrio esmerilado y condensaciones, bilaterales, de predominio periférico y en los lóbulos inferiores, que comprometen todo los lobulos pulmonares. Algunas de ellas de forma redondeada. Atelectasias lineales en ambas bases pulmonares No se identifican nódulos pulmonares mayores de 5 mm de diámetro. Esqueleto torácico sin lesiones traumáticas ni infiltrativas evidentes

Impresión diagnóstica:
Examen sin evidencias de tromboembolismo pulmonar. Neumonía multifocal con hallazgos altamente sugerentes de neumonía por CoVID - 19.